Tomografía computada de tórax
Hallazgos: Árbol traqueo bronquial y bronquios principales permeables. Pulmones adecuadamente insuflados. No se observan focos de condensación. Nódulo de 4 mm en lóbulo inferior izquierdo (imagen 201). Nódulo de 3 mm adyacente a cisura izquierda, con características de linfonodo típico (imagen 153). Superficies pleurales y pericárdicas sin alteraciones. Corazón de tamaño normal. Grandes vasos mediastínicos de calibre y trayecto normales. No se observan linfonodos mediastínicos mayores de 10 mm de diámetro menor. En el cuerpo vertebral de T3, existe lesión radiolucida con trabeculas en su interior que impresiona como hemangioma.
Impresión diagnóstica: Nódulo pulmonar de aspecto indeterminado.